Descripción de hallazgos: Árbol traqueo-bronquial principal permeable. Pulmones sin imágenes de condensación. Persisten sin cambios los nódulos pulmonares sólidos de 2 mm ubicados en el segmento superior del LID (imagen 137) y en el segmento medial de LM (imagen 202). Tampoco hay cambios en el nódulo subpleural del LID de 5 mm (imagen 234). Otro nódulo subsólido de 3 mm en el segmento apicoposterior del LSI, sin cambios (imagen 107). Los nódulos en vidrio esmerilado de 5 mm en el segmento medial del LM (imagen 191) y de 2 mm en segmento apical del lóbulo superior derecho (imagen 72), no han variado en tamaño y presentan tenue menor definición. No se observa aparición de otros nódulos. Superficies pleurales y pericardio sin alteraciones. Corazón de tamaño normal. Grandes vasos mediastínicos de calibre y trayecto normales. Pequeño vaso mediastínico subaórtico con un calibre de 2 mm, sin cambios. No se observa linfonodos mediastínicos o hiliares pulmonares aumentados de tamaño. Esqueleto torácico sin lesiones destructivas ni infiltrativas evidentes. No se visualiza el lóbulo tiroideo izquierdo.
Impresión: Pequeños nódulos pulmonares bilaterales estables en tamaño y número. Resto del examen sin variaciones significativas.